Tomografía computada de tórax
Hallazgos: Tráquea y bronquios fuentes permeables. Han aumentado los focos de relleno alveolar del LII, actualmente con extenso vidrio esmerilado y engrosamiento septal. Este foco ocupa actualmente el lóbulo inferior izquierdo y se extiende a parte del segmento apicoposterior del lóbulo superior izquierdo y a la língula. Oclusión del bronquio lobar inferior izquierdo y disminución de calibre de los bronquios segmentarios, posiblemente por secreciones. Aumento del derrame pleural izquierdo, siendo moderado. Atelectasias subsegmentarias dichas, sin cambios. Ha aumentado el leve derrame pleural de este lado. Nódulo solido en el segmento basal anterior del LID, estable (Imagen 240). Corazón de tamaño normal. Leve derrame pericárdico, sin cambios. Grandes vasos mediastínicos de trayecto y calibre normales. Algunas placas ateromatosas calcificadas aórticas. Adenopatías mediastínicas subaórticas y paratraqueal derecha de hasta 11 mm. Catéter epicutáneo subclavio derecho con extremo distal en vena cava superior. Resto sin cambios.
Impresión diagnóstica: Significativo aumento del foco de condensación pulmonar izquierdo. Signos de obstrucción bronquial lobar inferior izquierda. Derrame pleural bilateral, leve a derecha y moderado a izquierda. Nódulo sólido del LID, estable. Resto sin cambios significativos.